DESCRIPCIÓN DE HALLAZGOS: Tráquea y bronquios principales permeables y de calibre normal. No se observan focos de condensación ni nódulos pulmonares. Superficies pleurales normales, sin derrame ni engrosamientos nodulares. Grandes vasos de configuración y calibre conservado. Corazón de tamaño normal. No se observan linfonodos hiliares o mediastínicos aumentados de tamaño. Glándulas suprarrenales normales. Adenopatías axilares bilaterales y cervicales bajas posteriores. No se observan alteraciones en la estructura ósea.
IMPRESIÓN DIAGNÓSTICA: Adenopatías axilares y cervicales bajas.